Descripción de hallazgos:
Examen técnicamente adecuado, con buena opacificación de la arteria pulmonar y sus ramas. No se observan defectos de llene en el árbol arterial pulmonar compatibles con trombos. Tronco de la arteria pulmonar de 31mm de diámetro, con relación AP/Ao menor de 1. Cámaras cardiacas de tamaño conservado, con relación VD/VI < 1. Calcificaciones en vasos coronarios. Restantes grandes vasos mediastínicos de trayecto y calibre normal. Placas ateromatosas parcialmente calcificadas en aorta y vasos supraaórticos. No se observan linfonodos mediastínicos aumentados de tamaño. Superficies pleurales y pericardio sin alteraciones. Árbol traqueo-bronquial principal permeable. Pulmones sin imágenes de condensación. Tenues opacidades en vidrio esmerilado en el aspecto posterior de ambos lóbulos inferiores , posiblemente por decúbito. Bandas atelectásicas bibasales mayores a derecha. Escaso retículo y bronquiolectasias adyacentes a los cambios degenerativos osteofíticos en situación paravertebral derecha. Quiste de aspecto enfisematoso en lóbulo superior derecho y otro subpleural de 7 mm basal derecho. Esqueleto torácico sin lesiones de aspecto destructivo ni infiltrativo evidentes. Glándula tiroides aumentada de tamaño, particularmente del lóbulo tiroideo derecho, insinuándose hacia el mediastino anterior y con pequeña calcificación

Impresión diagnóstica:
Examen sin evidencias de tromboembolismo pulmonar. Ateromatosis aortocoronaria y de vasos supraaórticos. Bocio tiroideo.